Tomografía computada de tórax
Hallazgos: Tráquea y bronquios principales permeables. Paredes bronquiales levemente engrosadas. Parénquima pulmonar sin imágenes de condensación ni nódulos de aspecto sospechoso. No se observa derrame pleural. Corazón de tamaño normal. No se aprecia derrame pericárdico. Grandes vasos mediastínicos de trayecto y calibre conservado. Escasas placas de ateroma aórticas parcialmente calcificadas. Adenopatías en grupo cervical inferior izquierdo, prevasculares derechos, paratraqueales superiores e inferiores derechos, retrocrurales bilaterales e hiliares derechas aumentados de tamaño, de similar tamaño. A modo de ejemplo, el paratraqueal inferior derecho mide 16 mm. No se aprecia lesiones óseas traumáticas ni destructivas. Reservorio de quimioterapia en hemitórax derecho, con extremo distal de catéter en vena cava superior. Pequeños nódulos tiroideos izquierdos, sin cambios.
Impresión: Adenopatías cervicales e mediastínicas, sin cambios significativos. Ateromatosis aórtica.